Hallazgos: Árbol traqueo-bronquial principal permeable. Tubo traqueal a 32 mm de la carina. Ha disminuido de extensión el compromiso alveolar multifocal, principalmente por disminución de las áreas de vidrio esmerilado, principalmente hacia los lóbulos inferiores. Sin embargo, se han definido focos de condensación bilaterales, que adoptan distribución peribroncovascular, especialmente en los lóbulos superiores. El foco que compromete el segmento posterior del lóbulo superior derecho presenta una cavitación central con líquido y gas. Engrosamiento septal en el lóbulo superior izquierdo. Ha aumentado levemente el derrame pleural bilateral, que es moderado. Corazón de tamaño levemente aumentado. Leve cantidad de líquido pericárdico. Grandes vasos mediastínicos de trayecto y calibre normales. Várices en relación al esófago distal. No se observa linfonodos mediastínicos aumentados de tamaño. Esqueleto torácico sin lesiones traumáticas ni infiltrativas evidentes. Catéter venoso yugular derecho y catéteres yugular y subclavio izquierdos, con extremos distales en vena cava superior. Sonda enteral visible hasta el estómago. Persiste leve edema subcutáneo de la pared toracoabdominal.
Impresión: Disminución en extensión del compromiso alveolar bilateral, con resolución del vidrio esmerilado y aparición de focos de condensación bilaterales, uno de ellos cavitado en el lóbulo superior derecho. Derrame pleural bilateral moderado, de leve mayor cuantía que en estudio previo.